Descripción de hallazgos:
Tubo endotraqueal con su extremo distal insinuado en bronquio fuente derecho. Sonda enteral cuyo extremo distal se encuentra ubicado a nivel del antro gástrico. Vía venosa central yugular izquierda, con su extremo distal a nivel de vena cava superior. Tráquea y bronquios principales de calibre normal. Existe engrosamiento difuso de las paredes de los bronquios segmentarios, con zonas de oclusión de lúmenes por tapones mucosos. Hipoinsuflación pulmonar bilateral. Condensación en el segmento basal posterior derecho. Tracto parenquimatoso apical derecho de aspecto cicatricial. Pequeño nódulo de 2 mm en el segmento superior del lóbulo inferior derecho. No se identifica derrame pleural ni neumotórax. Aorta torácica elongada con calcificaciones parietales a nivel de su arco. Silueta cardíaca de tamaño normal. No se identifica derrame pericárdico.

Impresión:
Condensación a nivel del segmento basal posterior derecho. Pequeño nódulo pulmonar derecho de naturaleza indeterminada. Ateromatosis calcica de aorta torácica.